Tomografía computada de tórax
Antecedentes: Hernia diafragmática derecha. No se cuenta con exámenes previos.
Hallazgos: Vía aérea principal permeable. No se observa focos de condensación. Enfermedad pulmonar difusa caracterizada por engrosamiento intersticial periférico, asociado a vidrio esmerilado de distribución parcheada, de predominio peribroncovascular, con algunas bronquiolectasias por tracción, tanto peribroncovasculares como periféricas. No se observa panalización. Dos nódulos pulmonares contiguos en el segmento superior del lóbulo inferior derecho de 8 y 5 mm (imagen 33, serie 2). Nódulo de 5 mm paracisural en el lóbulo inferior derecho (imagen 25). No se observa derrame pleural. Grandes vasos mediastínicos permeables y de calibre conservado, con calcificaciones parietales aórticas y en el origen de troncos supraaórticos. Corazón aumentado de tamaño, con crecimiento de la aurícula izquierda. Calcificaciones coronarias. Marcapasos en región pectoral izquierda con electrodos con extremos en aurícula y ventrículo derechos. No se observa derrame pericárdico. Linfonodos mediastínicos paratraqueales superiores derechos e inferiores bilaterales, subcarinales, subaórticos e hiliares bilaterales aumentados de tamaño hasta 15 mm. Gran hernia diafragmática, prácticamente con todo el estómago ascendido al tórax, ubicado en la región paravertebral inferior derecha, con la curvatura menor hacia anterior. Esqueleto torácico sin lesiones infiltrativas. Acuñamiento de cuerpo vertebral T11.
Impresión: Hernia diafragmática, con ascenso gástrico al tórax y signos de vólvulo órgano axial. Enfermedad pulmonar difusa con elementos de fibrosis, inconsistente con UIP, por sus características puede corresponder a una neumonitis por hipersensibilidad. Adenopatías mediastínicas e hiliares bilaterales. Nódulos pulmonares derechos de naturaleza indeterminada. Ateromatosis cálcica aortocoronaria.